DESCRIPCIÓN DE HALLAZGOS:
Árbol traqueo bronquial principal permeable. Los numerosos nódulos pulmonares no presentan variaciones. El mayor de ellos se ubica en el segmento anterior del LSD y medie 15 mm. a mayoría de ellos en "vidrio esmerilado". El nódulo cavitado del segmento anterior del LII, de 6 mm, tampoco presenta variaciones. No se observa derrame pleural. No se observa linfonodos mediastínicos aumentados de tamaño. Aorta y arteria pulmonar de calibre normal. Silueta cardíaca de tamaño normal. Nódulos mamarios sin variaciones. Aumento de tamaño de la glándula tiroides, con varios nódulos hipodensos

IMPRESIÓN DIAGNÓSTICA:
Nódulos pulmonares estables en tamaño. Bocio multinodular y nódulos mamarios sin variaciones.